Hallazgos: Árbol tráqueo-bronquial principal permeable. Múltiples nódulos pulmonares, algunos con calcificaciones excéntricas y bordes espiculados, distribuidos bilateralmente en forma peribronquial. Focos de ocupación del espacio aéreo de aspecto masiforme de los lóbulos medio e inferior izquierdo, con algunas calcificaciones irregulares en su espesor, ya presentes en examen previo citado, la mayor a izquierda de 11 cm, la que impresiona haber aumentado de tamaño levemente, en especial en ambos lóbulos inferiores. Opacidades en vidrio esmerilado parcheadas bilaterales que acompañan los hallazgos antes descritos. Quistes pulmonares bilaterales con contenido aéreo de hasta 42 mm. de diámetro mayor. Corazón de tamaño normal. No se observa derrame pericárdico. Dilatación del tronco de la arteria pulmonar de hasta 37 mm. Disminución de calibre de la vena innominada, asociado a aumento de calibre de las venas acigo y hemiacigos. Adenopatías paratraqueales derechas y subcarinales de hasta 17 mm en su eje menor, de mayor tamaño y numero respecto del estudio previo. No se observa derrame pleural Esqueleto torácico sin evidencias de lesión ósea destructiva.
Impresión: Condensación pulmonares bilaterales masiformes compatibles con antecedente de linfoma, que dado su leve aumento de tamaño y aumento de adenopatías mediastínicas, pudieran corresponder a una progresión de su condición basal o una complicación sobreagregada, posiblemente inflamatoria-infecciosa. Correlacionar con antecedentes clínicos y controlar. Quistes pulmonares, nódulos calcificados y opacidades en vidrio esmerilado sugerentes de amiloidosis pulmonar asociado a neumonía intersticial linfoidea (LIP) Dilatación del tronco de la arteria pulmonar, que puede estar en contexto de hipertensión pulmonar.